TC de tórax

Hallazgos:
Árbol traqueobronquial principal permeable. No observo focos de condensación ni nódulos pulmonares de aspecto sospechoso. Nódulos centrolobulillares con densidad de vidrio esmerilado en segmentos apical, posterior y anterior del lóbulo superior derecho. Pleura y pericardio sin alteraciones. Grandes vasos mediastínicos de calibre normal. Corazón de tamaño normal. No se observa linfonodos mediastínicos aumentados de tamaño. No se identifica lesiones óseas de aspecto agresivo.

Impresión diagnóstica:
Nódulos centrolobulillares en lóbulo superior derecho, que pueden corresponder a enfermedad inflamatoria - infecciosa.